Informe de TC de tórax

Descripción de hallazgos:
El nódulo descrito en el segmento basal lateral del lóbulo inferior izquierdo, actualmente solo se ve representado por una opacidad plana, cuyo diámetro no supero los 5 mm, lo que representa una significativa disminución de tamaño, la imagen se asocia a retracción de la pleura adyacente, por lo que impresiona corresponder a una cicatriz. Persiste atelectasia cicatricial del segmento posterior del lóbulo superior derecho. Múltiples granulomas calcificadas pulmonares, atelectasia cicatricial del lóbulo superior derecho y linfonodos mediastínicos calcificados, más probablemente en el contexto de secuela de infección TBC. Ateromatosis aorto-coronaria. Dilatación de tronco y ramas de la arteria pulmonar, el tronco mide 3,4 cm. Resto sin variacion significativa.

Impresión:
Resolución del nódulo del LII, lo que sugiere origen infeccioso. Signos de hipertensión pulmonar y esclerosis valvular aortica. Granulomas pulmonares calcificados, sugerentes de secuela TBC.